Informe de TC de tórax

Hallazgos:
Árbol tráqueo-bronquial principal permeable. Presencia de secreción mucosa en traquea proximal a derecha. Grandes vasos mediastínicos de trayecto y calibre normal. Pulmones bien insuflados, no se observan focos de condensación ni nódulos. Discreto enfisema pulmonar paraseptal. No se observa derrame pleural ni neumotórax. Linfonodos mediastínicos de características normales. Corazón de tamaño normal.

Impresión diagnóstica:
Leve enfisema pulmonar.